TC de tórax

Antecedentes clínicos:
TVP a repetición. Obs N oculto.

Descripción de hallazgos:
Tráquea y bronquios permeables, de calibre conservado. Parénquima pulmonar sin focos de condensación ni nódulos sospechosos. Superficies pleurales normales, sin derrame. Aorta torácica y arteria pulmonar de calibre conservado. No se observan defectos de llene la circulación pulmonar que sugieran trombos. Corazón de tamaño normal. No se observan linfonodos hiliares o mediastínicos aumentados de tamaño. Estructura ósea sin lesiones.

Impresión:
Examen sin hallazgos significativos.